Descripción de hallazgos: Traquea y bronquios principales permeables. Ascenso del hemidiafragma izquierdo. No se observan imágenes de condensación. Pequeño nódulo de 3 mm en el segmento basal posterior del LII (Imagen 94). Atelectasias subsegmentarias bibasales y en lóbulo medio. Imagen quística de 10 mm en el segmento basal posterior del lóbulo inferior izquierdo, sin cambios. No se observa derrame pleural ni neumotórax. Grandes vasos mediastínicos de trayecto y calibre normales. Corazón de tamaño normal. Grandes vasos mediastínicos de trayecto y calibre normal. No se observan linfonodos mediastínicos aumentados de tamaño.
Impresión: Pequeño nódulo basal izquierdo de naturaleza indeterminada.